Informe de TC de tórax

Hallazgos:
Tráquea y bronquios principales permeables. Tenue patrón de vidrio esmerilado difuso, de predominio basal y perihiliar asociado a engrosamiento liso septal, pudiera ser por congestión. No se observan focos de condensación ni nódulos pulmonares sospechosos. Derrame pleural derecho de moderada cuantía, con densidad líquida y sin signos de loculación. Se asocia atelectasia subsegmentaria basal derecha. No identifico engrosamientos nodulares pleurales. No se observa neumotórax. Pericardio fino, sin alteraciones. Corazón de tamaño conservado. Grandes vasos mediastínicos permeables y de calibre conservado. Algunas placas ateromatosas calcificadas en el arco aórtico, aorta ascendente y en origen troncos supraaórticos. No se observan linfonodos mediastínicos mayores a 10 mm. Pequeño linfonodo en cadena mamaria interna derecha de 3 mm. No se observan lesiones óseas traumáticas ni destructivas. Nódulos tiroideos calcificados. Lesión nodular con densidad partes blandas y con leve realce, en pared torácica anterior derecha de 26 x 16 mm.

Impresión diagnóstica:
Algunos signos de congestión pulmonar. Derrame pleural moderado derecho. Leve ateromatosis aórtica y de vasos supraaórticos. Nódulo en pared torácica anterior derecha de naturaleza indeterminada. Se sugiere evaluación dirigida con ecografía. Nódulos tiroideos.